Tomografía computada de tórax
Hallazgos: Árbol tráqueo-bronquial principal permeable. Bronquiectasia cilíndrica aislada de la língula. Parénquima pulmonar sin imágenes de condensación. Pequeño nódulo calcificado de 2 mm en el segmento lateral del lóbulo medio, benigno. Corazón de tamaño normal. No se observa derrame pericárdico. No se observan linfonodos mediastínicos aumentados de tamaño. Hernia hiatal por deslizamiento de aproximadamente 58 x 46 mm, con ascenso del fondo gástrico al tórax. No se observa derrame pleural. Esqueleto torácico sin evidencias de lesión ósea destructiva.
Impresión diagnóstica: Hernia hiatal por deslizamiento. Bronquiectasia lingular.